TC de tórax
Hallazgos: Vía aérea principal permeable. Extensos focos de condensación y vidrio esmerilado que afectan casi la totalidad de ambos campos pulmonares, con indemnidad del aspecto anterior de los lóbulos medio y superiores, y de los ápices pulmonares. Además, se identifican signos de organización, predominantemente en los lóbulos inferiores. No se identifica derrame pleural. Corazón aumentado de tamaño. No se observa derrame pericárdico. Ateromatosis coronaria. Disminución de la densidad sanguínea, considerar anemia. Leve dilatación del tronco de la arteria pulmonar, mide 31 mm. Restantes grandes vasos mediastínicos de calibre normal. Ateromatosis aórtica y de vasos supraaórticos. Adenopatía paratraqueal inferior derecha de 10 mm. No se identifican lesiones óseas traumáticas ni destructivas. Esteatosis hepática. Lesiones quísticas renales bilaterales de hasta 31 mm a izquierda.
Impresión: Extenso compromiso pulmonar bilateral, con patrón altamente sugerente de neumonía multifocal por COVID-19. Leve dilatación del tronco de la arteria pulmonar, inespecífico. Cardiomegalia. Ateromatosis aortocoronaria y de vasos supraaórticos. Adenopatía mediastínica. Esteatosis hepática. Lesiones quísticas renales bilaterales.